Informe de TC de tórax

Hallazgos:
Árbol tráqueo bronquial principal permeable. No se observan focos de condensación. Pequeño nódulo pulmonar con tenue halo en vidrio esmerilado, ubicado en el segmento superior del lóbulo inferior derecho, no evidente en estudio previo, mide 3 mm (imagen 195). Enfisema centrolobulillar y paraseptal de predominio de lóbulos superiores con algunas bulas apicales, sin cambios significativos. No se observa derrame pleural. Pericardio, sin alteraciones. Corazón de tamaño normal. Ateromatosis cálcica de arterias coronarias. Dilatación de la aorta ascendente, mide hasta 43mm, sin cambios significativos. El tronco de la arteria pulmonar mide 29 mm. Ateromatosis de aorta torácica con presencia de algunas placas hipodensas de superficie irregular ubicada en el segmento descendente, marginales. No se observa linfonodos mediastínicos aumentados de tamaño. Focos de esclerosis a nivel de columna dorsal, costillas, escápula y clavícula a izquierda, compatibles con implantes secundarios, sin cambios significativos. Disminución de altura del cuerpo vertebral de T2 y T3, sin cambios.

Impresión:
Nódulo pulmonar derecho inespecífico. Se sugiere controlar. Resto sin cambios significativos.